HALLAZGOS:
Árbol traqueobronquial principal permeable. Focos de condensación parcheados de distribución periférica que comprometen todos los lóbulos, que comprometen menos del 20% del parénquima pulmonar. En LID determinan leve distorsión de la arquitectura y dilataciones bronquiolares, con áreas de respeto subpleural y asociada a una banda parenquimatosa. Nódulo sólido de 6 mm en el segmento basal posterior del LID (imagen 245). No se observa derrame pleural. Corazón de tamaño normal. Pericardio sin alteraciones. Grandes vasos mediastínicos de calibre normal. No se observan linfonodos mediastínicos aumentados de tamaño. Cambios postquirúrgicos de bypass gástrico. Esqueleto torácico sin lesiones de aspecto agresivo.

IMPRESIÓN:
Hallazgos altamente sugerentes de neumonía por COVID-19, con algunas características imagenológicas descritas en neumonía en organización. Nódulo pulmonar derecho presuntamente benigno. Se sugiere controlar con TC en 6-12 meses.